Descripción de hallazgos: Examen con artefacto de movimiento, que limita la interpretación. Árbol traqueo bronquial principal permeable. Persiste patrón de atenuación en mosaico caracterizado por opacidades parchadas en vidrio esmerilado alternadas con áreas de atrapamiento aéreo, engrosamiento del intersticio intralobulillar y bronquiectasias por tracción preferentemente peribroncovascular. Respecto a estudio previo hay leve mayor compromiso. No observo áreas de panalización. Persisten adenopatías en región paratraqueal inferior y subcarinal y aortopulmonar de hasta 10 mm de diámetro menor. No observo derrame pleural Aorta torácica de calibre normal. Arteria pulmonar aumentada de calibre de hasta 3.6 cm. Corazón de tamaño normal. No hay alteraciones pericárdicas.
Impresión diagnóstica: Enfermedad pulmonar difusa, con elementos de fibrosis, compatible con neumonitis por hipersensibilidad en estadio crónico con leve mayor compromiso respecto a examen previo. Signos de hipertensión pulmonar.